DESCRIPCIÓN DE HALLAZGOS: Vía aérea principal permeable. No se observa imágenes de condensación. Nódulo subsólido de 3 mm (imagen 175) en segmento superior del LII. Nódulo de 4 mm en este mismo lóbulo (imagen 179). Granulomas de hasta 3 mm, calcificados, benignos. Banda atelectásica en língula. Superficies pleurales y pericardio sin alteraciones. Corazón de tamaño normal. Grandes vasos mediastínicos de trayecto y calibre conservados. Ateromatosis cálcica aórtica. Índice de calcio coronario = 0 No se observa linfonodos mediastínicos ni axilares aumentados de tamaño. Esqueleto torácico sin lesiones traumáticas ni infiltrativas evidentes.
IMPRESIÓN DIAGNÓSTICA: Pequeños nódulos pulmonares inespecíficos. Ateromatosis aórtica.